TOMOGRAFÍA COMPUTADA DE TÓRAX

ANTECEDENTES:
Cáncer testicular. Seminoma. Se dispone de tomografía computada de mayo del 2018 para comparar.

DESCRIPCIÓN DE HALLAZGOS:
Tráquea y bronquios de calibre normal, permeables. No se identifican lesiones nodulares pulmonares ni áreas de condensación. Trazas de enfisema centrolobulillar. No hay evidencias de derrame pleural. Corazón de tamaño normal. Grandes vasos mediastínicos permeables y de calibre normal. No se han agregado adenopatías. No se identifica lesiones destructivas.

IMPRESIÓN:
Examen sin evidencias de diseminación al tórax. Mínimo enfisema pulmonar.